Hallazgos:
Adecuada opacificación de la arteria pulmonar y sus ramas. Se identifica un pequeño defecto de llene parcial en la rama para el segmento basal posterior del lóbulo inferior izquierdo. Existe menor representación del contraste en otras ramas subsegmentarias más distales en lóbulos inferiores, pero que pueden corresponder a artefactos de flujo. El resto de los grandes vasos mediastínicos de calibre normal, permeables. El tronco de la arteria pulmonar mide 25 mm. Corazón de tamaño normal, con relación VD/VI menor a 1. No se observa derrame pleural ni pericárdico. Adenopatías hiliares bilaterales de hasta 11 mm. Vía aérea principal permeable. Numerosos focos en vidrio esmerilado de predominio periférico y en menor cuantía peribroncovasculares que comprometen todos los lóbulos pulmonares, algunos de morfología redondeada, existiendo mayor compromiso de lóbulos inferiores y del lóbulo superior izquierdo. También se aprecian focos de condensación periféricos hacia el aspecto posterior de ambos lóbulos inferiores. No se observan lesiones óseas de aspecto agresivo. Hernia hiatal por deslizamiento.

Impresión:
Imagen sospechosa de tromboembolismo pulmonar de una rama segmentaria del lóbulo inferior izquierdo, de aspecto reciente y sin signos de sobrecarga ventricular derecha. Neumonía multifocal, con patrón altamente sugerente de COVID-19. Pequeña hernia hiatal.